Hallazgos:
Arbol traqueobronquial principal permeable. Numerosos linfonodos mediastínicos aumentados de tamaño, paratraqueales superiores e inferiores bilaterales, paraaórticos y aortopulmonares, subcarinales. Linfonodos hiliares bilaterales aumentados de tamaño. Opacidad focal nodular de 8 mm de diámetro en el lóbulo superior derecho de contorno irregular. Nódulo sólido de 7 mm de diámetro en el segmento basal ántero-medial del lóbulo inferior izquierdo. Nódulo sólido de 5 mm de diámetro en el segmento lingular inferior. Nódulo sólido de 4 mm de diámetro en el segmento lateral del lóbulo medio. Pequeño foco de condensación lobulillar en el segmento medial del lóbulo medio. Densidades periféricas en ambos pulmones de carácter inespecífico, posiblemente por fenómenos hipoventilatorios. Cámaras cardiacas de tamaño normal. No se observa derrame pericárdico.

Impresión diagnóstica:
Adenopatías hiliares y mediastínicas bilaterales., compatible con Sarcoidosis Nódulos pulmonares sólidos de naturaleza indeterminada.